Hallazgos: Pulmones adecuadamente insuflados. Árbol traqueo-bronquial principal permeable. No se observan focos de condensación. Tampoco se identifican nódulos mayores de 5 mm. No se observa engrosamiento ni derrame pleural. No hay evidencia de neumotórax. Corazón de tamaño normal. No se observa engrosamiento ni derrame pericárdico. Grandes vasos mediastínicos de trayecto y calibre conservado. No se observan adenopatías hiliares ni mediastínicas. El estudio dirigido con algoritmo óseo no revela fracturas.
Impresión: TC sin evidencia de lesión traumática.